Tomografía computada de tórax
Hallazgos: Vía aérea central permeable. Parénquima pulmonar adecuadamente insuflado, sin imágenes de condensación ni nódulos. No se demostró alteración de la pleura, ni pericardio. Superficies pleurales, pericardio sin alteraciones. Silueta cardíaca de tamaño normal. Aorta y arteria pulmonar de calibre normales. Cambios degenerativos en columna dorsal.
Impresión: Sin evidencia de diseminación torácica.